Tomografía computada de tórax
Descripción de hallazgos: Aorta torácica de calibre y trayecto conservados en todos sus segmentos. Engrosamiento parietal asimétrico de la pared aórtica con aspecto de cambios ateromatosos. Medidas de la aorta: Segmento Medida (mm) Anillo valvular aórtico 17 x 25 mm Porción sinusal 22 x 25 x 20 mm Unión sino-tubular 23 x 20 mm Aorta ascendente proximal 27 x28 mm Aorta ascendente distal 22x 21 mm Arco aórtico transverso 24 x24 mm Arco aórtico distal 22x 23 mm Istmo 22 x 23 mm Aorta descendente 21x 21 mm Aorta infradiafragmática 22 x 22 mm Aorta a la altura del tronco celíaco 22 x 20 mm Aorta a la altura de la arteria mesentérica superior 19 x 20 mm Aorta a la altura de las arterias renales 16 x 17 mm Aorta infrarrenal 16 x 16 mm Engrosamiento parietal distal en la arteria axilar izquierda asociado a disminución del calibre vascular a este nivel. También se observa un engrosamiento parietal mal delimitado de la arteria axilar derecha a este mismo altura y humeral proximal derecha, con disminución de calibre a este nivel. La arteria humeral izquierda está ocluida. Arteria pulmonar de calibre conservado, mide 23 mm de diámetro. Corazón de tamaño normal. No se observan adenopatías mediastínicas o hiliares. Superficies pleurales y pericardio sin alteraciones. Árbol traqueo-bronquial principal permeable. Pequeño traqueocele derecho. Pulmones adecuadamente insuflados, sin imágenes de condensación ni nódulos. Esqueleto torácico sin lesiones. Leve derrame pericárdico
Impresión: Hallazgos compatibles con cambios inflamatorios parietales que comprometen las arterias axilares y humeral proximal derecha. Oclusión de arteria humeral izquierda. Leve derrame pericárdico. Aterosclerosis aórtica.